Tomografía computada de tórax
Descripción de hallazgos: Tráquea y bronquios principales permeables. El nódulo que fue descrito en lóbulo inferior izquierdo ya no es visible. Engrosamiento plano en la cisura menor, sin cambios. No se demostró nuevos nódulos pulmonares. En cuanto a las lesiones óseas costales y vertebrales descritas están persisten, aunque con menor componente de partes blandas y mayor esclerosis, lo que sugiere fenómenos de reparación. En ambos hilios pulmonares y mediastino sub carinal hay ganglios de hasta 8 mm, que no han variado de forma significativa. Aorta, arteria pulmonar de calibre normales. Corazón de tamaño conservados. Timo prominente, sin cambios significativos.
Impresión: Control de neoplasia diseminada, que muestra resolución de un nódulo en el lóbulo inferior izquierdo, múltiples lesiones esqueléticas con menor componente de partes blandas y fenómenos reparativos. Adenopatías en hilios pulmonares y subcarinales, sin cambios, hiperplasia tímica.